Tomografía computada de tórax
Hallazgos: Examen técnicamente adecuado, con buena opacificación de la arteria pulmonar y sus ramas. Artefacto movimiento de predominio las bases. No se observan defectos de llene en el árbol arterial pulmonar compatibles con trombos. Tronco de la arteria pulmonar de 24 mm de diámetro. Cámaras cardiacas de tamaño conservado, con relación VD/VI < 1. Calcificaciones de arterias coronarias. Grandes vasos mediastínicos sin alteraciones. Ateromatosis calcificada aórtica. No se observan linfonodos mediastínicos aumentados de tamaño. Superficies pleurales y pericardio sin alteraciones. Árbol traqueo-bronquial principal permeable. Pulmones adecuadamente insuflados. Tenue foco en vidrio esmerilado de morfología redondeada en el segmento posterior del lóbulo superior derecho (imagen 141). Trazas de enfisema centroacinar. Engrosamiento pleural apical bilateral, mayor a derecha. Nódulo sólido en el segmento apical del lóbulo superior derecho de 5 mm (imagen 122), sin cambios. Esqueleto torácico sin lesiones. Cambios degenerativos de columna vertebral. Secuela de fracturas de las 3 - 4 - 5 - 6 costillas izquierdas. Importante hernia hiatal con ascenso del fondo y parte del cuerpo gástrico de mayor tamaño que en estudio previo.
Impresión: Examen sin evidencias de tromboembolismo pulmonar ni sangrado activo. Tenue foco en vidrio esmerilado del lóbulo superior derecho que podría tener un origen inflamatorio infeccioso. Enfisema pulmonar. Engrosamiento pleural apical bilateral. Nódulo sólido del lóbulo superior derecho de similar tamaño. Ateromatosis aórtica. Gran hernia hiatal.